TOMOGRAFÍA COMPUTADA DE TÓRAX

ANTECEDENTES CLINICOS: Ca pulmonar células no pequeñas. Se cuenta con tomografía previa del 16.09.09 para comparar. Con respecto a examen previo no se observa cambios en el tamaño de la masa hiliar derecha, que en la actualidad presenta un diámetro máximo de 6.5 cm. Se observa completamente ocluido los bronquios para los segmentos anterior y posterior del lóbulo superior derecho. El segmento apical del lóbulo superior derecho se encuentra rodeado por esta masa, permeable. Hacia distal la masa envuelve el bronquio del lóbulo medio y el bronquio del lóbulo inferior, sin ocluirlo. A izquierda los bronquios principales y sus ramas segmentarias se encuentran permeables. No se observan imágenes sugerentes de TEP. No se identifican nuevas masas pulmonares. Persiste el enfisema pulmonar y la fibrosis en especial hacia el aspecto posterior de los lóbulos inferiores. Corazón de adecuado tamaño, sin alteraciones. Aorta de trayecto y calibre habitual. Persiste la masa mediastínica anterior descritamente previamente, sin cambios significativos de tamaño, presentando un diámetro de hasta 3.2 cm. No observo derrame pleural ni pericárdico.

IMPRESIÓN:
Control de neoplasia pulmonar, sin variaciones significativas con respecto a TAC previo.